INFORME DE TC DE TÓRAX
HALLAZGOS: Vía aérea principal permeable. Algunas secreciones en el lumen de la tráquea. No se observa focos de condensación. Nódulo sólido con calcificación excéntrica de ubicación endobronquial segmentario anterior en el lóbulo superior izquierdo, de 9 mm (imagen 168), que determina dilatación focal bronquiolar. No se observa derrame pleural. Superficie pleural lisa. Grandes vasos mediastínicos permeables y de calibre normal. Corazón de tamaño normal. No se observa derrame pericárdico. No se identifica adenopatías. Glándula tiroides de densidad heterogénea. No se observa alteraciones de la pared torácica por este método. Esqueleto torácico sin lesiones destructivas.
IMPRESIÓN: Nódulo endobronquial en el lóbulo superior izquierdo, de naturaleza indeterminada.